INFORME DE TC DE TÓRAX
DESCRIPCIÓN DE HALLAZGOS: Examen limitado por artefacto de movimiento. Arteria pulmonar de calibre normal, adecuadamente contrastada. No se observan defectos de llene sugerentes de tromboembolismo pulmonar. Aorta de calibre normal con placas calcificadas en arco y aorta descendente. Corazon de tamaño normal. No se observan adenopatias mediastínicas. Traquea y bronquios principales permeables. No se observan focos de condensación ni masas pulmonares. No se observa derrame pleural.
IMPRESIÓN: Examen sin signos de tromboembolismo pulmonar.